Tomografía computada de tórax

Hallazgos:
Árbol tráqueo bronquial principal permeable. Tapones mucosos bronquiales en el lóbulo inferior izquierdo. No se observa foco de condensación. No se observan nódulos sospechosos. En adquisición espiratoria se observan algunas pequeñas áreas de atrapamiento aéreo hacia ambos lóbulos inferiores. Pequeña opacidad en vidrio esmerilado en el lóbulo inferior derecho de 5 mm. (imagen 205). Superficies pleurales y pericardicas sin alteraciones. Grandes vasos mediastínicos de trayecto y calibre conservado. Corazón de tamaño normal. El ganglio mediastínico superior descritos previamente no presenta cambios de morfología ni tamaño. El resto de los linfonodos mediastínicos e hiliares son de tamaño normal. No se observan lesiones traumáticas ni destructivas al esqueleto torácico en forma evidente.

Impresión diagnóstica:
Adenopatía mediastínica sin cambios. Pequeña opacidad en vidrio esmerilado basal derecho, posiblemente inflamatoria.